Hallazgos:
Se logra adecuado contraste a nivel de arteria pulmonar y ramas segmentarias. Defectos de llene desde la bifurcación de la arteria pulmonar, extendiéndose a ambas arterias pulmonares y sus ramas interlobares. Compromete las ramas de los segmentos apical y posterior del LSD, superior, lateral y posterior del LID, apicoposterior del LSI, superior, posterior y lateral del LII. Arteria pulmonar a nivel de la bifurcación de calibre normal, mide 29 mm. Cámaras cardiacas de tamaño normal, con desviación de septo y con relación VD/VI mayor a 1. Árbol tráqueo-bronquial principal permeable. Grandes vasos mediastínicos de trayecto y calibre normal. Pulmones sin imágenes de condensación ni nódulos. Atelectasia subsegmentarias a nivel de la língula, lóbulo medio y ambos lóbulos inferiores. No se observa derrame pleural. No se observa linfonodos mediastínicos aumentados de tamaño.

Impresión diagnóstica:
Tromboembolismo pulmonar que se extiende desde la bifurcación de la arteria pulmonar a ambas arterias pulmonares y sus ramas segmentarias previamente descritas, con signos de sobrecarga ventricular derecha.